TC de tórax

Descripción de hallazgos:
Tráquea y bronquios principales permeables. Pulmones bien insuflados, no se observa imágenes de condensación. Nódulos de 3 mm en segmento apical del lóbulo superior derecho (imagen 87) y en segmento medial del lóbulo medio (imagen 193), sin cambios significativos. No han aparecido nuevos nódulos. Superficies pleurales y pericardio sin alteraciones. Corazón de tamaño normal. Grandes vasos mediastínicos de trayecto y calibre normal. Pequeño calibre de arteria vertebral derecha, que puede corresponder a hipoplasia, sin cambio. Linfonodo paraaórtico izquierdo de 11 mm (antes 9 mm). Restantes linfonodos mediastínicos estables en tamaño y número. Esqueleto torácico sin lesiones traumáticas o de aspecto agresivo.

Impresión:
Leve aumento de tamaño de adenopatía paraaórtica inferior izquierda. Nódulos pulmonares sin cambios respecto a estudio previo.